TC de tórax
Hallazgos: Tubo traqueal a 2 cm de la carina. Bronquios permeables. En el parénquima pulmonar persisten los nódulos cavitados compatibles con embolia séptica sin cambios significativos. Derrame pleural bilateral mayor a derecha con discreto aumento al comparar con estudio previo. Condensación atelectásica en ambos lóbulos inferiores asociado al derrame. No se observa neumotórax. Grandes vasos de trayecto normal. Corazón sin variaciones. Derrame pericárdico. Prótesis valvular aórtica. Linfonodos mediastínicos e hiliares normales.